Informe de TC de tórax
Descripción de hallazgos: Vía aérea principal permeable. El foco de condensación del lóbulo superior derecho ha disminuido levemente tamaño, principalmente su extensión en el segmento anterior. Persiste condensación peribroncovascular del lóbulo inferior derecho y pequeños focos de relleno alveolar peribroncovasculares en el pulmón izquierdo. El derrame pleural bilateral ha disminuido significativamente, siendo laminar a derecha y leve a izquierda. Catéter múltiplepropósito en el espacio pleural derecho basal lateral. Grandes vasos mediastínicos de calibre conservado. Calcificaciones parietales aórticas y en arterias coronarias. Corazón de tamaño normal. No se observa derrame pericárdico. Catéter central derecho con extremo distal en vena cava superior. Algunos linfonodos mediastínicos e hiliares aumentados de tamaño hasta 13 mm, sin cambios significativos. Cambios de aspecto secuelar en columna vertebral dorsal, mencionados en examen anterior.
Impresión diagnóstica: Neumonía multifocal, con leve disminución del compromiso pulmonar. Significativa disminución del derrame pleural bilateral. Resto sin variaciones significativas.